Informe de TC de tórax

Hallazgos:
Árbol traqueo-bronquial principal permeable. Escasas secreciones mucosas en la tráquea. No se observan focos de condensación ni nódulos sospechosos. Atelectasia parcial pasiva del lóbulo inferior izquierdo. Leve engrosamiento septal y retículo periférico de predominio superior, sin cambios. Aumento del derrame pleural izquierdo y aparición de leve derrame pleural derecho. Corazón de tamaño normal. Calcificaciones coronarias y en el plano mitral. Engrosamiento y derrame pericárdico sin variaciones significativas. Adenopatías paratraqueales, hiliares y subcarinales de hasta 16 mm, de similar tamaño. Resto sin cambios significativos que consignar.

Impresión:
Aumento del moderado derrame pleural izquierdo y aparición de leve derrame derecho. Engrosamiento y derrame pericárdico sin variaciones significativas. Resto sin cambios significativos que consignar.